Tomografía computada de tórax
Hallazgos: Vía aérea central permeable. Foco de condensación del lóbulo inferior izquierdo con componente atelectásico. Área de opacidad en vidrio esmerilado en el segmento apical del lóbulo superior derecho. Enfisema centrolobulillar y paraseptal de ambos lóbulos superiores. Leve a moderado derrame pleural izquierdo. Grandes vasos mediastínicos de trayecto y calibre conservados, con algunas placas de ateroma parietales aórticas y de troncos supraaórticos. Cámaras cardiacas de tamaño conservado, con calcificaciones en las arterias coronarias. No se observa linfonodos mediastínicos aumentados de tamaño.
Impresión: Leve derrame pleural izquierdo. Condensación atelectásica en el LII asociado al derrame. Area en vidrio esmerilado en el lóbulo superior derecho inespecífico que puede ser de origen inflamatorio-infeccioso. Enfisema pulmonar. Ateromatosis cálcica aórtica y de troncos supraaórticos y de arterias coronarias.